Hallazgos:
Adecuado contraste de la arteria pulmonar, no se observan defectos de llenado de tipo agudo ni crónico que sugieran trombos. Tronco arterial pulmonar dilatado, mide 31 mm. Corazón aumentado de tamaño, con dilatación del VI y de las aurículas. Leve cantidad de líquido pericárdico. Aorta torácica permeable y de calibre normal. No se observaron adenopatías ni derrame pleural. Vía aérea principal permeable. No se observa focos de condensación ni nódulos pulmonares. Sin lesiones óseas de carácter agresivo. Moderada cantidad de líquido libre peritoneal. Dilataciones venosas en la región axilar derecha.

Impresión:
Sin evidencias de tromboembolismo pulmonar. Dilatación de la arteria pulmonar. Dilatación del VI y de las aurículas.